TC DE TÓRAX

HALLAZGOS:
Árbol traqueo bronquial principal permeable. No se observa focos de condensación pulmonar. No se observa derrame pleural. Las estructuras vasculares mediastínicas no presentan alteraciones. No se observan linfonodos mediastínicos aumentados de tamaño. Cámaras cardíacas de tamaño normal. No se observa derrame pericárdico.